Tomografía computada de tórax
Hallazgos: Tráquea y bronquios principales permeables, sin cambios. Pulmones adecuadamente insuflados. Opacidades reticulares periféricas bilaterales, sin cambios significativos. Sin focos de condensación. Nódulo de 6 mm en lóbulo superior izquierdo (imagen 75), sin cambios. No se identifican nuevos nódulos. Pleura y pericardio sin alteraciones. Corazón de tamaño normal, con engrosamiento de las paredes del ventrículo izquierdo. Aumento de calibre de la arteria pulmonar, mide hasta 31 mm, sin cambios. Ateromatosis aórtica. Linfonodos mediastínicos e hiliares menores a 10 mm. No se observan lesiones óseas destructivas. Catéter con reservorio en hemitórax superior derecho con extremo distal en la aurícula derecha.
Impresión: Nódulo pulmonar indeterminado sin cambios. Signos de enfermedad pulmonar intersticial difusa sin cambios significativos.